TC de tórax
Hallazgos: Árbol tráqueo-bronquial principal permeable. No se observa imágenes de condensación. Opacidades reticulonodulares, asociadas a áreas de vidrio esmerilado, bronquiectasias y bronquiolectasias por tracción, de predominio periférico y basal. No se observa panalización. No se observa derrame pleural. No se observa linfonodos mediastínicos aumentados de tamaño. Extensas calcificaciones en válvula aortica. La aorta presenta los siguientes diámetros · Plano valvular 27 mm. · Porción sinusal 31 mm. · Unión sinotubular 29 mm. · Aorta ascendente 33 mm · Cayado aortico 27 mm · Istmo 25 mm · Aorta descendente 21 mm Placas de ateroma calcificadas parietales en aorta descendente y en origen de arteria subclavia izquierda. Corazón de tamaño conservado. Calcificaciones en arterias coronarias. Leve derrame pericardico.
Impresión: Calcificaciones de válvula aortica. Ateromatosis de aorta descendente, arteria subclavia izquierda y arterias coronarias. Leve derrame pericardico. Signos de enfermedad pulmonar difusa con elementos de fibrosis.